Hallazgos:
Vía aérea principal permeable. No se observa focos de condensación, tampoco nódulos de carácter sospechoso. No se identifica derrame pleural. Grandes vasos mediastínicos permeables. Corazón con aumento de grosor de las paredes del VI. No se observa derrame pericárdico. Calcificaciones en arterias coronarias. No se observaron adenopatías. Alteración difusa de la densidad ósea, impresiona en contexto de nefropatía crónica. No se visualiza la glándula tiroides. Clip metálico paratraqueal posterosuperior izquierdo.

Impresión diagnóstica:
Ateromatosis coronaria. Hipertrofia ventricular izquierda.